Informe de TC de tórax
Hallazgos: Árbol traqueo-bronquial principal permeable. Pulmones bien insuflados, sin imágenes de condensación. Imágen masiforme lobulada en la base del hemitórax derecho de 45 mm de díámetro mayor dependiente de la porción cefálica del segmento hepático VII que desplaza a los vasos pulmonares. Demuestra similar densidad que el parénquima hepático en las distintas fases del examen y presenta irrigación por la vena porta, sin desplazar ni afectar su calibre a este nivel. No se observan nódulos pulmonares sospechosos. La superficie diafragmática es parcialmente evaluable a este nivel. Nódulo pleural izquierdo de 3 mm (imagen 181). No se observa derrame pleural. Corazón de tamaño normal. Pericardio sin alteraciones. Grandes vasos mediastínicos de trayecto y calibre normal. No se observan linfonodos mediastínicos, axilares o cervicales inferiores aumentados de tamaño. No se observan lesiones óseas traumáticas ni destructivas.
Impresión: La imagen observada en la base del hemitórax derecho impresiona corresponder a una hernia diafragmática con parénquima hepático. Puede ser útil evaluar con RM de hígado con contraste si clínicamente se justifica.